TC de tórax
Hallazgos: Derrame pleural derecho de leve a moderada cuantía, sin evidencias de loculación. No se observa enriquecimiento ni aumento de grosor de las hojas pleurales con el uso de medio de contraste. Pulmones bien insuflados, sin sombras de condensación. Pequeño nódulo poligonal de aspecto benigno en el segmento anterior del lóbulo superior derecho. El árbol traqueo bronquial principal se observa permeable. Las estructuras vasculares mediastínicas no presentan alteraciones. No se observan linfonodos mediastínicos aumentados de tamaño.